TOMOGRAFÍA COMPUTADA DE TÓRAX

HALLAZGOS:
Aorta torácica de calibre y trayecto conservados en todos sus segmentos. Tronco de la arteria pulmonar de 22 mm de diámetro. No se identifican defectos de llene arteriales compatibles con trombos. Cámaras cardiacas de tamaño conservado, con relación VD/VI < 1. Grandes vasos mediastínicos sin alteraciones. No se observan linfonodos mediastínicos aumentados de tamaño. Superficies pleurales y pericardio sin alteraciones. Árbol traqueo-bronquial principal permeable. Múltiples focos de vidrio esmerilado de distribución difusa en el pulmón derecho, mayor en lóbulo medio y segmento apicoposterior del lóbulo superior, en esta última ubicación se aprecian confluentes con algunas zonas de condensación. Nódulo sólido de base pleural, de morfología ovalada, de bordes bien definidos, de 7 mm en el segmento posterior del lóbulo superior izquierdo. Esqueleto torácico sin lesiones de aspecto agresivo. En las porciones visibles de abdomen se identifica lesiones de aspecto quístico hepáticas. Colecistolitiasis.

IMPRESIÓN DIAGNÓSTICA:
Focos difusos de vidrio esmerilado a derecha, confluentes hacia los segmentos superiores, de naturaleza indeterminada. Considerar proceso proliferativo y origen inflamatorio - infeccioso dentro de los diagnósticos diferenciales. Controlar. Nódulo pulmonar izquierdo, indeterminado.